Tomografía computada de tórax

Hallazgos:
Examen moderadamente limitado por artefacto de movimiento respiratorio. Tráquea y bronquios principales permeables, secreciones ocupando el aspecto lateral derecho de la tráquea. En cuanto a la imagen parahiliar derecha permanece sin variaciones significativas, presenta un realce heterogéneo con la inyección de medio de contraste, alcanzando un calibre de aproximadamente 1.7 cm, el resto de los nódulos pulmonares descritos en el estudio previo permanecen sin variación. Hay leve derrame pleural bilateral, de ubicación intracisural a derecha. Cambios post quirúrgicos de cirugía de recambio valvular caracterizado por burbujas de gas en el mediastino anterior y en la pared torácica anterior, cerclaje de alambre esternal y dos drenajes mediastínicos subcifoídeos, no observo colecciones. La aorta y la arteria pulmonar se presentan permeables. No observo adenopatías mediastínicas. Válvula protésica aórtica.

Impresión:
Control post operatorio de cirugía de recambio valvular aórtico. Nódulo pulmonar espiculado en la región hiliar derecha, de acuerdo con valoración clínica considerar su estudio histológico. Leve derrame pleural bilateral. Cambios post quirúrgicos del mediastino anterior y pared torácica anterior.